Hallazgos: Árbol traqueo-bronquial principal permeable. Tubo traqueal con extremo a 16 mm de la carina. Pulmones hipoinsuflados. Nódulo de 4 mm en el segmento apical del lóbulo superior derecho (imagen 45). Derrame pleural leve y atelectasias pasivas basales bilaterales. Corazón de tamaño normal. Pericardio sin alteraciones. Grandes vasos mediastínicos de trayecto y calibre normales. Ateromatosis aórtica y de arterias coronarias. No se observan linfonodos mediastínicos aumentados de tamaño. Esqueleto torácico sin lesiones traumáticas ni infiltrativas evidentes. Catéter venoso subclavio derecho con extremo en vena cava superior.
Impresión: Derrame pleural leve y atelectasias pasivas basales bilaterales. Nódulo pulmonar derecho de naturaleza indeterminada. Ateromatosis aórtica y de arterias coronarias.